TC de tórax

Hallazgos:
Árbol traqueo-bronquial principal permeable. No observo imágenes de condensación ni nódulos de aspecto sospechoso. Bandas atelectásicas en el lóbulo superior derecho. Superficies pleurales y pericardio sin alteraciones. Corazón de tamaño normal. Grandes vasos mediastínicos de trayecto y calibre normales. El tronco de la arteria pulmonar mide 21 mm. No se observa linfonodos mediastínicos aumentados de tamaño. Esqueleto torácico sin lesiones.

Impresión diagnóstica:
Examen sin hallazgos de diseminación en el tórax de primario conocido.